DESCRIPCIÓN DE HALLAZGOS:
Arbol traqueobronquial permeable, de calibre conservado. Nódulos calcificados sin cambios. No se observa nódulos visualizados en el segmento anterior del lóbulo superior derecho. No se observa derrame pleural. Grandes vasos mediastínicos de calibre conservado. El tronco de la arteria pulmonar mide 24 mm, la aorta ascendente 27 mm y la aorta descendente 23 mm. Corazón de tamaño normal, pericardio sin alteraciones. Linfonodo retrocrural levemente aumentado de tamaño, sin cambios respecto a examen previo. No se observan otros linfonodos mediastínicos, hiliares ni parietales aumentados de tamaño.

IMPRESIÓN DIAGNÓSTICA:
Nódulos pulmonares calcificados sin cambios. Regresión de nódulos pulmonares visualizados previamente en el segmento anterior del lóbulo superior derecho.